TC de tórax

Hallazgos:
Vía aérea principal permeable, con secreciones en la tráquea y bronquios fuentes. No se observa focos de condensación. Tenues densidades micronodulares mal definidas periféricas y peribroncovasculares en los lóbulos superiores. Leve enfisema pulmonar paraseptal. Algunos nódulos pulmonares bilaterales sólidos, de hasta 5 mm. Nódulo pulmonar sólido, con tenues calcificaciones periféricas, de contornos algo lobulados, de 9 mm en el segmento basal anteromedial del lóbulo inferior izquierdo (imagen 238). No se observa derrame pleural. Grandes vasos mediastínicos de calibre normal. Calcificaciones parietales aórticas. Corazón de tamaño normal. Calcificaciones en arterias coronarias. No se observa adenopatías mediastínicas. Esqueleto torácico sin lesiones destructivas. Pequeños quistes renales derechos. Calcificación puntiforme en el seno renal izquierdo.

Impresión:
Nódulos pulmonares bilaterales de naturaleza indeterminada. Enfisema pulmonar leve. Signos de bronquiolitis respiratoria. Ateromatosis aortocoronaria. Microlitiasis renal izquierda.